Tomografía computada de tórax

Descripción de hallazgos:
Traqueostomía posicionada a 28 mm de la carina. Se han retirado los tubos de drenaje pleurales izquierdos. Catéteres venosos derecho e izquierdo en vena cava superior y sonda avanzada hacia el abdomen sin cambios. Ha aparecido mínimo neumotórax apical izquierdo. Atelectasia parcial de los lóbulos inferiores, algo menor a derecha. Disminución del derrame pleural izquierdo, con persistencia en la región basal posterior que se confunde también con el líquido periaórtico. Persiste el derrame derecha de leve cuantía. También ha disminuido el edema de partes blandas toracoabdominales izquierdas. Resto sin cambios significativos.

Impresión diagnóstica:
Mínimo neumotórax izquierdo. Disminución del derrame pleural izquierdo. Leve derrame pleural derecho sin variaciones significativas. Resto del estudio sin cambios significativos.